Informe de TC de tórax
Descripción de hallazgos: Artefacto de movimiento que limita evaluación. Tubo endotraqueal a 35 mm de la carina. Secreciones en bronquio principal derecho. No se observa imagen de condensación. Atelectasias subsegmentarias en lóbulos inferiores. Finas bandas atelectásicas en lóbulos superior derecho, medio y língula. Cambios de aspecto cicatricial pleuroapicales bilaterales. No se observan nódulos pulmonares sospechosos. Nódulo calcificado en lóbulo superior derecho, benigno. Pequeñas opacidades nodulares centrolobulillares en vidrio esmerilado en segmento ápico posterior del lóbulo superior izquierdo. Imagen quística aislada de 7 mm paraseptal en lóbulo superior derecho. Leve derrame pleural izquierdo y mínimo derecho. Corazón de tamaño normal. Pericardio sin alteraciones. Grandes vasos mediastínicos de trayecto y calibre normal. Placas calcificadas aórticas y en origen del tronco braquiocefálico derecho. No se aprecian linfonodos mediastínicos aumentado de tamaño. Esqueleto torácico sin lesiones traumáticas ni destructivas. Pequeña hernia de Morgagni con contenido de tejido adiposo, sin signos de complicación. Catéter venoso central derecho con extremo distal en vena cava superior. Sonda enteral con extremo distal infradiafragmático. Nódulos suprarrenales bilaterales de hasta 35 mm.
Impresión: Opacidades centrolobulillares en vidrio esmerilado en lóbulo superior izquierdo, que pueden estar en contexto de un proceso inflamatorio - infeccioso. Leve derrame pleural izquierdo. Ateromatosis aórtica y de vasos supraaórticos.